HALLAZGOS: Arteria pulmonar adecuadamente contrastada y permeable, mide 21 mm a nivel del tronco. No se observa defectos de llene sugerentes de trombos en sus ramas principales ni segmentarias. Corazón de tamaño conservado, sin imágenes sugerentes de trombos intracavitarios. Árbol traqueo bronquial principal permeable. Ateromatosis calcica de aorta y arterias coronarias. Pulmones bien insuflados, sin imagenes de condensación. No se observa derrame pleural. No se observa linfonodos mediastínicos aumentados de tamaño. Hernia hiatal paraesofágica. Escoliosis severa de columna dorsal.
IMPRESIÓN DIAGNÓSTICA: Examen negativo para tromboembolismo pulmonar. Ateromatosis calcica de aorta y arterias coronarias. Hernia hiatal paraesofágica. Escoliosis severa.